TOMOGRAFÍA COMPUTADA DE TÓRAX
HALLAZGOS: Adecuado contraste de la arteria pulmonar y sus ramas principales. No se observa defectos de llene sugerentes de trombos. Tronco arterial pulmonar de calibre normal. Cámaras cardíacas de tamaño conservado, sin derrame pericárdico. Derrame pleural bilateral leve, mayor a izquierda y mayor que en examen previo. Catéter yugular derecho con extremo distal en vena cava superior. Tráquea y bronquios principales permeables. Ocupación por secreciones de los bronquios segmentarios y subsegmentarios basales posteriores y laterales de los lóbulos inferiores. Ha aparecido pequeño foco de condensación periférico en el segmento posterior del lóbulo superior derecho. Opacidades nodulares centrolobulillares en los lóbulos inferiores, algunas con distribución en "árbol en brote". Resto del estudio sin cambios significativos.
IMPRESIÓN: Sin evidencias de tromboembolismo pulmonar. Foco de relleno condensación del lóbulo superior derecho y signos de bronquiolitis infecciosa de los lóbulos inferiores. Derrame pleural bilateral leve mayor que en examen previo. Resto sin cambios.